Hallazgos:
Traquea y bronquios permeables. Moderada derrame pleural bilateral con densidad en rango líquido con signo de estar levemente loculado en la región superior del hemitórax izquierdo. Condensación en ambos lóbulos inferiores en relación al derrame descrito. En ambos lóbulos superiores se observan opacidades de relleno alveolar, mayor en el pulmón izquierdo que puede corresponder a focos infecciosos. Arteria subclavia derecha nace en la región medial y superior de la aorta y pasa por detrás del esófago, lo que constituye una variante. Ateromatosis aórticas y de arterias coronarias. Aurícula derecha aumentada de tamaño. No se observan linfonodos mediastínicos o hiliares aumentados de tamaño. Compromiso óseo esclerótico parcheado difuso, compatible con enfermedad metastásica.

Impresión:
Ca de próstata. Metástasis óseas. Moderado derrame pleural bilateral con signos de estar loculado en el lado izquierdo. Las opacidades de relleno alveolar visible en los lóbulos superiores pueden corresponder a focos infecciosos. Arteria subclavia derecha aberrante como variante. Ateromatosis aórtica y de arterias coronarias.